Tomografía computada de tórax

Descripción de hallazgos:
Árbol tráqueo bronquial permeable. No se observan imágenes de condensación ni nódulos sospechosos. Pequeña costilla intratorácica que nace del tercio distal de la sexta costilla derecha. Corazón de tamaño normal. Grandes vasos mediastínicos sin alteraciones. No se observa linfonodos mediastínicos ni hiliares aumentados de tamaño. Esqueleto torácico sin alteraciones.

Impresión:
Costilla intratorácica.